Hallazgos: Se logra adecuado contraste a nivel de arteria pulmonar y sus ramas segmentarias. No se identifican defectos de llene endoluminales compatibles con trombos. Arteria pulmonar de calibre normal, mide hasta 19mm de diámetro maximo. La relación ventrículo derecho - ventrículo izquierdo es menor a 1 y no se observa desviación del tabique interventricular hacia la izquierda. Aorta torácica, levemente elongada, con algunas calcificaciones parietales en relación al arco aórtico. Tronco arteriales supraaoórticos permeables. Corazón de tamaño normal, sin derrame pericardico. Árbol tráqueo-bronquial principal de calibre normal y permeable. Pequeño divertículo traqueal póstero lateral derecho de 5 mm. Pulmones bien insuflados. Imágenes de aspecto cicatricial apicales bilaterales. No hay derrame pleural ni neumotórax. No se observa linfonodos mediastínicos mayores a 10 mm.
Impresión diagnóstica: Examen negativo para TEP. Imágenes cicatriciales en ambos ápices pulmonares. Ateromatosis aórtica.